Hallazgos:
Examen técnicamente adecuado, con buena opacificación de la arteria pulmonar y sus ramas. No se observa defectos de llene en el árbol arterial pulmonar compatibles con trombos. Tronco de la arteria pulmonar de calibre normal. Cámaras cardiacas de tamaño conservado, con relación VD/VI < 1. Restantes vasos mediastínicos de trayecto conservado. Calcificaciones parietales en la aorta y en el origen de los troncos supraaórticos. Superficies pleurales y pericardio sin alteraciones. Pequeña hernia hiatal por deslizamiento. No se observa adenopatías mediastínicas. Linfonodos hiliares derechos levemente aumentados de tamaño hasta 8 mm. Árbol traqueo-bronquial principal permeable. Engrosamiento difuso de las paredes bronquiales, más acentuado en los lóbulos inferiores, con algunas impactaciones en la vía aérea distal. Pulmones sin imágenes de condensación. Atelectasias bibasales. Patrón en mosaico pulmonar en los lóbulos inferiores, con disminución del número de estructuras vasculares en las zonas de menor densidad. Nódulo sólido adyacente al hilio derecho, mide 12 mm, produce leve retracción del parénquima adyacente, que pudiese corresponder a una adenopatía. Fractura por aplastamiento del cuerpo vertebral de T5.

Impresión:
Examen sin evidencias de tromboembolismo pulmonar. Signos de bronquiolitis constrictiva en los lóbulos inferiores. Nódulo pulmonar hiliar derecho, que puede corresponder a adenopatía y linfonodos hiliares derechos levemente aumentados de tamaño. Fractura por aplastamiento del cuerpo vertebral T5 de aspecto antiguo. Ateromatosis aórtica. Hernia hiatal.